Tomografía computada de tórax
Hallazgos: Vía aérea central permeable. Masa de bordes espiculados en segmento basal posterior del lóbulo inferior derecho, sin variaciones significativas de tamaño. Persisten los nódulos pulmonares sólidos bilaterales descritos en exámenes previos, los cuales han aumentado discretamente de tamaño, entre 1 y 2 mm. Ha aparecido un nódulo solido de 5 mm en el segmento basal posterior del lóbulo inferior derecho. No se observa derrame pleural ni neumotórax. Aorta permeable, de calibre normal. Tronco de la arteria pulmonar mide 31 mm. Corazón de tamaño normal. No se observan linfonodos mediastínicos mayores de 10 mm. Numerosas lesiones blásticas en esqueleto torácico. Reservorio de quimioterapia con catéter con extremo en vena cava superior.
Impresión: Masa pulmonar derecha neoplásica sin variaciones significativas. Discreto aumento de tamaño de los nódulos pulmonares bilaterales y aparición de nódulo en el lóbulo inferior derecho. Aumento de calibre de la arteria pulmonar. Lesiones osteoblásticas del esqueleto torácico .